Hallazgos: Aorta torácica de calibre y trayecto conservados. No se observa flap de disección, hematoma intramural ni cambios inflamatorios perivasculares. Medidas de la aorta: Anillo valvular 25 x 18 mm Porción sinusal 25 x 25 x 26 mm Unión sino-tubular 24 X 22 mm Aorta ascendente proximal 25 x 27 mm Aorta ascendente distal 27 x 28 mm Arco 25 x 26 mm Istmo 20 x 19 mm Aorta descendente 20 x 21 mm Tronco de la arteria pulmonar de 25 mm de diámetro. Corazón de tamaño normal. Válvula aórtica con tres velos, con calcificaciones. El score de calcio de la válvula aórtica es de 2392 UA. Placas de ateromatosis calcificadas aortocoronarias y de vasos supraaórticos, con mayor compromiso del origen de la arteria subclavia izquierda. No se observa linfonodos mediastínicos aumentado de tamaño. No se observa derrame pleural. Placa pleural calcificada pequeña en el lóbulo superior derecho, inespecífica. Árbol traqueo-bronquial principal permeable. No se observa imágenes de condensación ni nódulos sospechosos. Áreas de vidrio esmerilado peribroncovasculares de distribución parcheada en los lóbulos inferiores, asociadas a leve dilatación bronquiolar, de predominio derecha, sin panalización, que comprometen menos del 7% del parénquima pulmonar. Esqueleto torácico sin lesiones traumáticas ni infiltrativas. Disminución difusa de la densidad hepática compatible con esteatosis. Adelgazamiento parenquimatoso renal izquierdo de aspecto cicatricial.
Impresión: Signos de valvulopatía aórtica. Ateromatosis aortocoronaria y de vasos supraaórticos. Los hallazgos descritos en el parénquima pulmonar son sugerentes de enfermedad pulmonar difusa en contexto de enfermedad de base.